TOMOGRAFÍA COMPUTADA DE TÓRAX

DESCRIPCIÓN DE HALLAZGOS:
Placas ateromatosas en aorta descendente y arterias coronarias. Persiste el flap de disección aórtica que se extiende distal al nacimiento de la arteria subclavia izquierda, y se prolonga hasta la aorta abdominal, caudal al origen de las arterias renales. Persisten los focos de reentrada descritos en estudio anterior, más evidentes a nivel de hiato aórtico, por encima del nivel de origen de la arteria renal derecha y en relación al origen de la izquierda. Las medidas de la aorta son: · Región sinusal: 30 mm. · Aorta ascendente: 34 mm. · Aorta descendente proximal: 34 x 29 mm. · Aorta descendente distal: 30 x 26 mm. Tronco de la arteria pulmonar mide 28 mm de diámetro. Corazón de tamaño normal. Linfonodos mediastínicos de tamaño normal. Superficies pleurales y pericardio sin alteraciones. Árbol traqueo-bronquial principal permeable. Pulmones adecuadamente insuflados, sin imágenes de condensación Nódulos pulmonares sólidos bilaterales, el mayor de ellos mide 8mm y se encuentra adosado a la pleura del segmento apical del LSD (imagen 45) Esqueleto torácico sin lesiones de aspecto agresivo.

IMPRESIÓN:
Disección aórtica tipo B. Nódulos pulmonares sólidos de naturaleza indeterminada.